DESCRIPCIÓN DE HALLAZGOS: Vía aérea central permeable. Parénquima pulmonar de volumen normal con enfisema leve de distribución preferente centrolobulillar y predominio en lóbulos superiores. Escasas opacidades centrolobulillares en lóbulos superiores, consistente con bronquiolitis respiratoria. En la imagen en espiración se observa atrapamiento aéreo. No observo nódulos pulmonares mayores de 6 mm. Corazón y vasos mediastino de calibre y trayecto normal, calcificación leve aortocoronaria.
IMPRESIÓN DIAGNÓSTICA: Enfisema pulmonar leve asociado a signos de bronquiolitis respiratoria, entidades vinculadas al hábito tabáquico. Ateromatosis cálcica aortocoronaria.